Hallazgos: Árbol traqueo-bronquial principal permeable. Pulmones adecuadamente insuflados, sin imágenes de condensación ni nódulos. Superficies pleurales y pericardio sin alteraciones. Corazón aumentado de tamaño a expensas de las cavidades izquierdas. Gruesas calcificaciones en la válvula aórtica. Dilatación de la aorta ascendente con un diámetro de 48 mm en la porción tubular. La aorta descendente mide 28 mm. No se observan calcificaciones parietales en la aorta. Leve derrame pericárdico. No se observan linfonodos mediastínicos aumentados de tamaño. Esqueleto torácico sin lesiones traumáticas ni infiltrativas evidentes.
Impresión diagnóstica: Aneurisma de aorta ascendente. Valvulopatía aórtica. Cardiomegalia. Derrame pericárdico leve.